Informe de TC de tórax
Hallazgos: Arteria pulmonar y sus ramas lobares y segmentarias permeables, sin imágenes intraluminales sugerentes de trombos. El tronco de la arteria pulmonar de calibre aumentado, mide 3.56 cms Aorta de elongada con calcificaciones parietales difusas, de calibre normal Severa cardiomegalia y con relación VD/VI 1.51 No observo linfonodos mediastínicos aumentados de tamaño. Tráquea y bronquios principales permeables. Condensación atelectásica de basal izquierda y atelectasia segmentaria a nivel de la lingula. Leve a moderado derrame pleural bilateral mayor a izquierda. Resto de los pulmones no presentan nódulos ni focos de condensación. Esófago dilatado con nivel hidroaéreo. Severos cambios degenerativos a nivel de la columna dorsal que determinan escoliosis de convexidad derecha.
Impresión diagnóstica: Exámen sin signos actuales de TEP hasta ramas segmentarias. Signos de Hipertrofia cardiaca derecha. Atelectasia segmentaria de la lingula y condensación atelectásica de basal izquierda Leve a moderado derrame pleural mayor a izquierda.